Tomografía computada de tórax

Hallazgos:
Árbol tráqueo bronquial permeable. Grandes vasos mediastínicos de trayecto y calibre normal. Placas de ateroma calcificadas en arco aórtico. Pulmones adecuadamente insuflados, no se observan condensaciones. Nódulo pulmonar sólido de 5 mm en segmento lingular inferior del lóbulo superior izquierdo. Nódulo pulmonar sólido de 2 mm en el segmento basal lateral del lóbulo inferior izquierdo. Nódulo de 5 mm en el segmento basal anterior del lóbulo inferior derecho. No se observan linfonodos mediastínicos aumentados de tamaño. Corazón de tamaño normal.

Impresión:
Nódulos pulmonares de naturaleza indeterminada sin cambios respecto previo del 03/ 04 /2012.